Informe de TC de tórax

Hallazgos:
Tubo de drenaje en relación a colección mediastínica anterior, ya visualizada en examen previo. Dicha colección impresiona con mayor componente líquido que en examen previo, con gas en su interior., mide aproximadamente 17 x 3.9 x 3.8 cm en su componente anterior. La extensión de esta colección se proyecta hacia cefálico hacia el espacio cervical anterior, sin compromiso de los planos grasos cervicales adyacentes y hacia caudal hasta el nivel diafragmático sin compromiso de los vasos mediastínicos. El componente paracardíaco derecho mide 73 mm medidos en el eje axial e impresiona loculada, y ha permanecido estable en los controles imagenológicos, Persiste foco de relleno alveolar con vidrio esmerilado rodeado de un halo denso y un área cavitada, en segmento anterior del lóbulo superior derecho. Múltiples nódulos sólidos de diferente tamaño y distribución al azar, ya visualizados en exámenes anteriores, compatibles con diseminación secundaria de enfermedad de base, sin variaciones significativas. Corazón y grandes vasos mediastínicos sin cambios. No se observan linfonodos mayores a 10 mm. No se observan lesiones óseas destructivas en este examen.

Impresión:
Colección mediastínica anterior, según lo descrito, que impresiona de mayor cuantía que en examen previo. Imagen sugerente de infarto pulmonar en evolución en lóbulo superior derecho. Múltiples nódulos sólidos pulmonares bilaterales, compatibles con enfermedad metastásica de neoplasia ya conocida.